Tomografía computada de tórax

Hallazgos:
Árbol traqueo tráqueo- bronquial principal permeable. Pulmones bien insuflados, no se identifica focos de condensación ni nódulos sospechosos. No se identifica derrame pleural ni pericárdico. Grandes vasos mediastínicos de trayecto y calibre normal. No se identifica adenopatías mediastínicas ni hiliares. Algunos linfonodos calcificados axilares izquierdos. Corazón de tamaño normal. El esqueleto torácico no presenta lesiones traumáticas ni destructivas.

Impresión:
Examen sin hallazgos patológicos.